INFORME DE TC DE TÓRAX

HALLAZGOS:
Examen técnicamente adecuado, con buena opacificación de la arteria pulmonar y sus ramas principales. No se observan defectos de llene en el árbol arterial pulmonar compatibles con trombos. El tronco de la arteria pulmonar mide 29 mm de diámetro. Cámaras cardiacas de tamaño conservado, con relación VD /VI menor a 1. Grandes vasos mediastínicos sin alteraciones. No se observa linfonodos mediastínicos aumentados de tamaño. Superficies pleurales y pericardio sin alteraciones. Árbol tráqueo bronquial principal permeable. Pulmones hipoinsuflados, con atelectasia de los segmentos basales posteriores de ambos lóbulos inferiores y en la língula. Se identifican al menos 4 pequeños nódulos sólidos menores de 3 mm.

IMPRESIÓN DIAGNÓSTICA:
Examen sin evidencias de tromboembolismo pulmonar. Atelectasias bi basales.